Tomografía computada de tórax

Descripción de hallazgos:
Árbol traqueo-bronquial principal permeable. No se observan imágenes de condensación. Nódulos pulmonares en segmento apical y anterior del lóbulo superior derecho, sin cambios (imagen 38, 43, 71). Los nódulos sólidos descritos a nivel del segmento lateral del lóbulo medio y segmento basal anterior del lóbulo inferior derecho, permanecen estables (imagen 99 y 101). Nódulo sólido subpleural en segmento basal posterior del lóbulo inferior derecho, ha aumentado de tamaño, mide 4 mm, medía 2 mm (imagen 137). La imagen poligonal descrita en el segmento basal ántero-medial del lóbulo inferior izquierdo permanece estable (imagen 133). Ha aparecido un nódulo pulmonar de 3 mm en segmento apical del lóbulo superior derecho (imagen 41). Pequeño quiste pulmonar aislado de 7 mm en lóbulo superior derecho. Superficies pleurales y pericardio sin alteraciones. Corazón de tamaño normal. Calcificaciones valvulares aórticas. Grandes vasos mediastínicos de calibre y trayecto conservado. Linfonodos mediastínicos, sin cambios respecto a estudio previo. No se observan lesiones óseas destructivas en esqueleto torácico. Reservorio subcutáneo anterior derecho con catéter con extremo en vena cava superior.

Impresión:
Nódulo pulmonar en el lóbulo superior derecho no visualizado en examen previo y nódulo basal posterior del LII de leve mayor tamaño. Resto del examen sin cambios significativos respecto a estudio previo.